TC de tórax

Descripción de hallazgos:
Aorta torácica y abdominal permeable, de calibre y trayecto conservados en todos sus segmentos. Ateromatosis cálcica parietal aorto-iliaca y de ramas viscerales, con algunas placas ulceradas. Vasos supra aórticos de calibre normal, permeables. Arterias ilíacas comunes, ilíacas internas e ilíacas externas permeables y de calibre conservado. Tronco celíaco y arteria mesentérica superior permeables, sin áreas de estenosis. Arteria mesentérica inferior permeable. Arterias renales permeables, de calibre conservado, con placas de ateroma en su origen, que no producen estenosis significativa. No se observan otras formaciones aneurismáticas, flaps de disección, hematoma aórtico ni signos de sangrado activo.. Tronco de la arteria pulmonar de 27 mm de diámetro. Eje porto-espleno-mesentérico y venas hepáticas permeables. Vena cava inferior y venas ilíacas comunes, ilíacas internas e ilíacas externas permeables, de calibre y trayecto normales. Corazón de tamaño normal. Calcificaciones coronarias. Linfonodos mediastínicos y retroperitoneales de tamaño normal. Leve derrame pleural bilateral. Superficies pleurales sin alteraciones. Árbol traqueo-bronquial principal permeable. Secreciones escasas en tráquea distal. Infiltrado en vidrio esmerilado en posiciones declives asociado a engrosamiento septal, probablemente de causa congestiva. No se observan nódulos sospechosos. Hígado de forma, tamaño y densidad normales, sin lesiones focales. Vía biliar de calibre normal. Vesícula biliar distendida, de pared fina, con contenido hiperdenso en su lumen en posición declive, probablemente por barro biliar. Páncreas, bazo y glándulas suprarrenales de forma y tamaño normales. Riñones bien posicionados, de forma y tamaño normales. Lesión hipodensa de 4 mm en el tercio medio del riñón izquierdo, inespecífica, probablemente quística. Área de adelgazamiento parenquimatoso focal en el tercio superior del riñón izquierdo, compatible con cicatriz. No se observa nefrolitiasis ni hidronefrosis. Vejiga poco distendida, con contenido homogéneo. Próstata de tamaño normal. Estómago no distendido. Intestino delgado y colon de calibre normales. Divertículos de colon descendente y sigmoides sin signos de complicación. No se observa líquido libre peritoneal.

Impresión diagnóstica:
Examen sin evidencias de síndrome aórtico agudo. Ateromatosis cálcica aórtica, iliaca y de ramas viscerales. Ateromatosis cálcica coronaria. Signos de congestión pulmonar, asociado a leve derrame pleural bilateral. Barro biliar. Lesión hipodensa renal izquierda, insepecífica, probablemente quística. Cicatriz renal izquierda. Divertículos de colon sin signos de complicación.